Descripción de hallazgos:
Vía aérea central principal permeable. Pulmones parcialmente insuflados. No se identifican imágenes de condensación. Bandas parenquimatosas biapicales. Nódulos sólidos de 3 y 2 mm en lóbulo superior izquierdo (imágenes 40 y 61 respectivamente) y de 6 mm en segmento basal lateral del lóbulo inferior derecho (imagen 203). Grandes vasos mediastínicos de calibre conservado. Placas ateromatosas mixtas en arco aórtico, aorta descendente y troncos supraaórticos. Tronco arterial pulmonar de calibre normal. Corazón de tamaño normal. Calcificaciones extensas en vasos coronarios. Pericardio fino, sin derrame. Superficies pleurales sin alteraciones. Múltiples adenopatías axilares bilaterales, retropectorales, cervicales inferiores bilaterales y algunas dorsales posteriores, con las de mayor tamaño axilares y retropectorales que miden hasta 26 mm en su eje menor. Algunas de las adenopatías en la región retropectoral derecha tienden a confluir. Pequeñas adenopatías en cadenas mamarias internas, retrocrurales bilaterales y epipericárdicas bilaterales de hasta 9 mm. Pequeña adenopatía paratraqueal inferior derecha de 10 mm. Resto de los linfonodos en mediastino menores de 10mm. Esqueleto torácico sin lesiones infiltrativas evidentes. Fusión parcial del aspecto anterior de los cuerpos vertebrales T11 y T12. Secuelas de fracturas de arcos costales bilaterales. Área de engrosamiento del plano dermo-epidérmico en la pared anterior izquierda del tórax, con un espesor de hasta 9 mm. También se observa una lesión nodular de 20 mm en el plano dermo-epidérmico de la pared torácica antero inferior izquierda.

Impresión:
Pequeños nódulos pulmonares indeterminados. Múltiples adenopatías axilares, retropectorales, en cadenas mamarias internas y cervicales bajas bilaterales. Engrosamiento y lesión nodular del plano dermo-epidérmico, que de estimarse necesario pudiera ser mejor caracterizado con ecografía. Enfermedad ateromatosa de vasos coronarios y aórtica.